Informe de TC de tórax

Descripción de hallazgos:
Examen limitado por falta de opacificación ramas segmentarias de la arteria pulmonar. No se observan defectos de llene en el árbol arterial pulmonar compatibles con trombos. Tronco de la arteria pulmonar de 22 mm de diámetro. Cámaras cardiacas de tamaño conservado, con relación VD/VI < 1. Grandes vasos mediastínicos sin alteraciones. No se observan linfonodos mediastínicos aumentados de tamaño. Superficies pleurales y pericardio sin alteraciones. Árbol traqueo-bronquial principal permeable. Pulmones adecuadamente insuflados, sin imágenes de condensación ni nódulos sospechosos. Esqueleto torácico sin lesiones traumáticas ni infiltrativas evidentes. Sobredistensión de la cámara gástrica y de esófago torácico.

Impresión:
Examen sin evidencias de tromboembolismo pulmonar.